Informe de TC de tórax
Hallazgos: Aorta de calibre normal. No se observa imagen de hematoma intramural. No se observa disección de la íntima. El árbol tráqueo bronquial principal se observa permeable. El tronco de la arteria pulmonar se observa de calibre normal. No se observa defecto de llene sugerente de trombo. Cámaras cardíacas de tamaño normal. No se observa derrame pleural. No se observa derrame pericárdico. Calcificaciones en arterias coronarias.